TC de tórax
Hallazgos: Árbol traqueo-bronquial principal permeable. Pulmones bien insuflados, sin imágenes de condensación. Mínimo reticulado periférico bilateral inespecífico, no evolutivo. Opacidades hipoventilatorias posteriores bilaterales. Micronódulos periféricos en ambos lóbulos superiores, probablemente en relación con hábito tabáquico, sin cambios. Nódulo sólido bilobulado de 11 mm en segmento basal lateral del LII (imagen 214), y nódulo parcialmente sólido de 4 mm en el segmento apicoposterior del LSI (imagen 100), ambos sin cambios. Nódulos calcificados bilaterales, benignos. No han aparecido nódulos pulmonares sospechosos. Leve enfisema centrolobulillar. No se observa derrame pleural ni neumotórax. Corazón de tamaño normal. Leve derrame pericárdico, sin cambios. No se observan linfonodos mediastínicos ni axilares mayores de 10 mm. Fracturas parcialmente consolidadas de los arcos costales anteriores derechos 2do, 3ero y 4to. Leves cambios degenerativos de la columna dorsal. Leve aumento de tamaño del lóbulo tiroideo derecho, sin cambios. Vesícula con contenido denso sugerente de colelitiasis.
Impresión diagnóstica: Leve reticulado periférico, compatible con enfermedad intersticial, estable. Estabilidad de los nódulos pulmonares izquierdos. Leve derrame pericárdico, sin cambios. Fracturas costales derechas parcialmente consolidadas.